Hallazgos:
Traquea y bronquios principales permeables. Extenso enfisema paraseptal y centroacinar de predominio a nivel de ambas bases, donde se observa mayor severidad del compromiso. Pequeños nódulos pulmonares a nivel del segmento apical derecho y ápico posterior izquierdo, que miden menos de 3 mm. Algunos nódulos calcificados en el pulmón derecho, el de mayor tamaño en el segmento lateral del lóbulo medio, que mide 10 mm. Corazón de tamaño normal. Pericardio sin alteraciones. Calcificaciones parietales a nivel aórtico, de vaso supraaórtico y arterias coronarias. La arteria pulmonar mide hasta 33 mm. No se observa derrame pericárdico ni derrame pleural. Linfonodos calcificados a nivel subcarinal y paratraqueal derecho. Signos de espondilosis dorsal. Aéreobilia. Quistes renales bilaterales.

Impresión:
Extenso enfisema bilateral paraseptal y centro acinar. Pequeños nódulos pulmonares bilaterales de naturaleza indeterminada. Ateromatosis aórtica, de vasos supraaórticos y arterias coronarias. Dilatación del tronco de la arteria pulmonar, lo que sugiere signo indirecto de hipertensión pulmonar.